INFORME DE TC DE TÓRAX

DESCRIPCIÓN DE HALLAZGOS:
Árbol tráqueo-bronquial principal permeable. No se identifica imágenes de condensación. En el segmento ápico-posterior del lóbulo superior izquierdo se identifica pequeño nódulo calcificado de 2 mm, benigno. Pequeño nódulo en vidrio esmerilado de 5 mm en el lóbulo superior derecho (imagen 49), inespecífico. Pleura sin alteraciones. No se identifica derrame pericárdico. En mediastino anterior se identifica imagen nodular ovalada sólida de límites bien definidos y superficie lisa, cuya medida en el eje axial es de 35 x 10 mm, que se encuentra en contacto con la aorta ascendente, con un aparente fino plano adiposo de clivaje entre dichas estructuras. Grandes vasos mediastínicos de calibre conservado. El tronco de la arteria pulmonar mide 24 mm y la aorta ascendente mide 33 mm. Placas ateromatosas aórticas, algunas de ellas calcificadas. Como variante anatómica se identifica origen de la arteria vertebral izquierda desde el cayado aórtico. No se identifica linfonodos mayores a 10 mm. No se identifica lesiones óseas destructivas en el presente estudio. Nódulo hipodenso tiroideo en el lóbulo derecho de 7 mm. Pequeña calcificación mamaria derecha.

IMPRESIÓN DIAGNÓSTICA:
Nódulo sólido mediastínico anterior, que puede corresponder a timoma. Pequeño nódulo tiroideo derecho.